TC DE TÓRAX
HALLAZGOS: Árbol tráqueo-bronquial principal permeable. Traqueocele posterior derecho La aorta ascendente mide 29 mm, la descendente 24 mm. El tronco de la arteria pulmonar principal mide 31 mm Pulmones bien insuflados, sin sombras de condensación. Se observa una opacidad nodular de 7mm en segmento superior del lobulo inferior derecho, alargada, de aspecto benigno. Linfonodos cisurales izquierdos No se observa derrame pleural. No se observa linfonodos mediastínicos ni axilares aumentados de tamaño. Corazón de tamaño normal. Esqueleto torácico sin alteraciones.
IMPRESIÓN: Sin hallazgos sugerentes de diseminación secundarias de su enfermedad de base. Aumento de calibre de la arteria pulmonar.